Hallazgos: Se explora dirigidamente el territorio de la arteria pulmonar y ramas principales, arterias lobares, segmentarias y alguna subsegmentarias. Todos los vasos explorados presentan calibre normal, sin defectos endoluminales sugerentes de tromboembolismo. Tráquea y bronquios de calibre normal, permeables. Banda atelectásica subsegmentaria en lóbulo inferior izquierdo y en lóbulo medio. No se identifican áreas de condensación ni lesiones nodulares pulmonares. No hay evidencias de derrame pleural. Corazón de tamaño normal. Calcificaciones de arterias coronarias. En este estudio no gatillado se observa aparente dilatación de la raíz aórtica hasta aproximadamente 46 mm. Arteria pulmonar de calibre conservado. Aorta de calibre normal, levemente elongada. Tronco vasculares supraaórticos de calibre normales. No se identifican adenopatías en mediastino. Pared torácica conservada. No se identifican lesiones óseas destructivas. Cambios postquirúrgicos en cámara gástrica.
Impresión: Examen sin evidencias de tromboembolismo pulmonar. Leve calcificación en arterias coronarias. Dilatación de la raíz aórtica.